HALLAZGOS:
Tráquea y bronquios principales permeables, de calibre normal. No se observa foco de condensación, nódulos, derrame pleura ni neumotórax. Linfonodo paracavo derecho de 9 mm, inespecífico y sin cambios. No se observa linfonodos de más de 10 mm en mediastino. Corazón de tamaño normal. Sin derrame pericárdico. Grandes vasos mediastínicos de trayecto y calibre normal. Leve dilatación de arterias bronquiales superiores hasta 2,6 mm. Esqueleto torácico sin lesiones infiltrativas.

IMPRESIÓN:
Estudio sin hallazgos de diseminación.